Tomografía computada de tórax

Hallazgos:
Examen técnicamente adecuado, con buena opacificación de la arteria pulmonar y sus ramas. No se observan defectos de llene en el árbol arterial pulmonar compatibles con trombos. Tronco de la arteria pulmonar de 24 mm de diámetro. Cámaras cardiacas de tamaño conservado, con relación VD/VI < 1. Grandes vasos mediastínicos sin alteraciones. Arteria bronquial derecha que se origina de la aorta descendente se encuentra dilatada, mide hasta 3 mm No se observan linfonodos mediastínicos aumentados de tamaño. Superficies pleurales y pericardio sin alteraciones. Árbol traqueo-bronquial principal permeable. Múltiples opacidades nodulares mal definidas peribroncovasculares en el segmento anterior del lóbulo superior derecho y segmento medio del lóbulo medio. Atelectasia del segmento posterior del lóbulo superior derecho asociado a bronquiectasias varicosas, granulomas calcificados y área central con densidad líquida de 17 mm. Atelectasia subsegmentaria en segmento medial del lóbulo medio y segmento apicoposterior del lóbulo superior izquierdo. Esqueleto torácico sin lesiones traumáticas. Imágenes hipodensas en cuerpos vertebrales cervicales y dorsales.

Impresión:
Examen sin evidencias de tromboembolismo pulmonar. Opacidades nodulares peribroncovasculares en lóbulo superior derecho y lóbulo medio de probable origen inflamatorio infeccioso. ¿Reactivación de TBC? Cambios de aspecto secuelar en segmento posterior del lóbulo superior derecho, con una imagen de aspecto flegmonosa. Dilatación de bronquial derecha. Imágenes hipodensas de cuerpos vertebrales de columna cervical y dorsal.